Informe de TC de tórax
Hallazgos: Traqueostomía con su extremo a 58 mm de la carina. Árbol traqueo-bronquial principal permeable. Ha disminuido el engrosamiento parietal de la vía aérea superior descrito previamente. Atelectasias en segmento basal posterior del lóbulo inferior izquierdo. Se han resuelto los focos de vidrio esmerilado descritos en exámenes previos pero han aparecido otros pequeños focos en el LSD y en segmento basal posterior izquierdo. No se observan nódulos. Engrosamiento del intersticio axial y periférico bilateral. Mínimo derrame pleural bilateral. Pericardio sin alteraciones. Corazón de tamaño normal. Grandes vasos mediastínicos de trayecto y calibre normales. No se observan linfonodos mediastínicos mayores de 10 mm de diámetro menor. Esqueleto torácico sin lesiones traumáticas ni infiltrativas evidentes. Catéter venoso subclavio izquierdo con extremo distal en aurícula derecha. Neumoperitoneo en contexto post quirúrgico reciente, que se extiende hacia el mediastino anterior, sin delimitarse colecciones liquidas. Gastrostomía, impresiona bien situada.
Impresión: Mínimo derrame pleural bilateral. Atelectasias bibasales, mayor a izquierda. Signos de edema intersticial. Pequeños focos de vidrio esmerilado bilaterales, inespecíficos. Neumoperitoneo y neumomediastino leve, en contexto post quirúrgico reciente.